Hallazgos:
Pulmones hiperinsuflados, presentan enfisema moderado a severo de predominio en lóbulos superiores. Nódulo de 5 mm en lóbulo inferior izquierdo (imagen 121) Nódulo subpleural de 4 mm en lóbulo superior izquierdo (imagen 72). opacidad focal mal delimitada peribronquial en lóbulo inferior izquierdo aproximadamente 7 mm (imagen 152). Calcificaciones en aorta torácica. Corazón y grandes vasos del mediastino de calibre y trayecto normal. No se demostró adenopatías en mediastino.

Impresión:
Nódulos pulmonares y opacidad focal peribronquial, de aspecto indeterminado, se sugiere controlar. Moderado a severo enfisema pulmonar. Ateromatosis de la aorta torácica.